DESCRIPCIÓN DE HALLAZGOS:
Árbol traqueo-bronquial principal permeable. No se observa imágenes de condensación ni nódulos sospechosos. Nódulos calcificados bilaterales menores de 3 mm, benignos. Enfisema pulmonar bilateral de predominio paraseptal. Bronquectasias y bronquiolectasias por tracción asociadas a retículo de predominio periférico y tenue vidrio esmerilado, con un área de panalización en el lóbulo medio, sin categórico gradiente craneocaudal. Destacan algunos focos peribroncovasculares de vidrio esmerilado en los lóbulos superiores y en los segmentos superiores de los lóbulos inferiores. Superficies pleurales y pericardio sin alteraciones. No se observa derrame. Corazón de tamaño normal. Aorta ascendente mide 48 mm, aorta descendente proximal mide 41 mm, ambas aumentadas de calibre. Tronco de la arteria pulmonar mide 31 mm. Ateromatosis cálcica aortica y coronaria. No se observa linfonodos mediastínicos aumentados de tamaño. Esqueleto torácico sin lesiones traumáticas ni infiltrativas evidentes. Foco de enostosis cabeza humeral izquierda.

IMPRESIÓN DIAGNÓSTICA:
Enfisema y signos de enfermedad pulmonar intersticial fibrosante. Los focos de vidrio esmerilado de los lóbulos superiores pueden corresponder a proceso inflamatorio - infeccioso sobreagregado o a exacerbación. Aorta dilatada. Ateromatosis cálcica aortocoronaria. Leve dilatación del tronco de la arteria pulmonar.